Informe de TC de tórax
Hallazgos: Examen técnicamente adecuado, con buena opacificación de la arteria pulmonar y sus ramas. No se observan defectos de llene en el árbol arterial pulmonar compatibles con trombos. Tronco de la arteria pulmonar de 25 mm de diámetro. Cámaras cardiacas de tamaño conservado, con relación VD/VI < 1. No se observa derrame pericárdico. Grandes vasos mediastínicos sin alteraciones. No se observan linfonodos mediastínicos aumentados de tamaño. Leve a moderado derrame pleural bilateral, asociado a atelectasias pasivas de los segmentos basales de ambos lóbulos inferiores. Árbol traqueo-bronquial principal permeable. No se observan nódulos mayores a 4 mm. Esqueleto torácico sin lesiones traumáticas ni infiltrativas evidentes.
Impresión: Examen sin evidencias de tromboembolismo pulmonar. Leve a moderado derrame pleural bilateral, asociado a atelectasias pasivas de los segmentos basales de ambos lóbulos inferiores.